Informe de TC de tórax

Hallazgos:
Árbol traqueo-bronquial principal permeable. Pulmones adecuadamente insuflados, sin imágenes de condensación ni nódulos mayores a 6 mm. Bandas atelectásicas subsegmentarias basales bilaterales. No se observa derrame pleural ni pericárdico. Corazón de tamaño normal. Cámaras cardíacas VD/VI < 1, Defecto de llene hipodenso y endoluminal, que determina dilatación de rama arterial segmentaria posterior del lóbulo inferior derecho. Grandes vasos mediastínicos de trayecto y calibre normales. Ateromatosis mixta aórtica. No se observan linfonodos mediastínicos aumentados de tamaño. Esqueleto torácico con cambios degenerativos.

Impresión:
Tromboembolismo pulmonar agudo en rama arterial del segmento posterior del lóbulo inferior derecho, sin signos de sobrecarga cardíaca. Bandas atelectásicas subsegmentarias bibasales Ateromatosis aórtica de componente mixto.